TOMOGRAFÍA COMPUTADA DE TÓRAX
HALLAZGOS: Árbol traqueo-bronquial principal permeable, con tubo traqueal insinuado en bronquio fuente derecho. Atelectasia casi completa de los lóbulos inferiores. Lesión quística aérea de pared fina de 25 mm en lóbulo inferior derecho. Se identifican 3 nódulos pulmonares sólidos, el mayor tamaño de 4 mm en segmento anterior del lóbulo superior derecho (imágenes 141, 158 y 175). Leve derrame pleural bilateral, con componente cisural a izquierda. Disminución de calibre y ausencia de opacificación de vena yugular interna derecha, compatible con trombosis crónica. Como variante anatómica se identifica una arteria subclavia derecha aberrante y tronco común para las arterias carótidas comunes. Pequeño defecto de llene parcial en rama arterial pulmonar subsegmentaria basal lateral del lóbulo inferior derecho. Tronco de la arteria pulmonar mide 30 mm. Cámaras cardiacas de tamaño conservado, con relación VD/VI < 1. No se observa derrame pericárdico. No se observan linfonodos mediastínicos aumentados de tamaño. Esqueleto torácico sin lesiones traumáticas ni infiltrativas. Nódulo hipodenso en lóbulo tiroideo derecho de 28 mm y otro nódulo pequeño en el lóbulo izquierdo. Sonda enteral con extremo distal intraabdominal. Catéter yugular derecho de la vena cava superior.
IMPRESIÓN: Nódulos pulmonares bilaterales, de naturaleza indeterminada. Tromboembolismo pulmonar subsegmentario basal derecho, de aspecto agudo, sin signos de sobrecarga ventricular derecha. Atelectasias bibasales, mayor a izquierda. Derrame pleural bilateral leve. Signos de trombosis crónica de la yugular interna derecha. Nódulo tiroideo derecho, se sugiere estudio dirigido. Intubación monobronquial derecha.